Informe de TC de tórax

Descripción de hallazgos:
Árbol tráqueo-bronquial principal permeable. Atelectasias subsegmentarias en lóbulos superiores. Condensaciones y atelectasias que comprometen parcialmente los lóbulos inferiores. No se observa nódulos mayores de 4 mm. Derrame pleural laminar izquierdo. No se observa linfonodos mediastínicos aumentados de tamaño. Corazón de tamaño normal. Grandes vasos mediastínicos de trayecto y calibre normales. Calcificaciones en la pared aórtica. Enfisema de las partes blandas del aspecto lateral derecho de la pared toráxico.

Impresión:
Condensación y atelectasias bibasales. Derrame pleural laminar izquierdo. Ateromatosis aórtica.